Tomografía computada de tórax
Hallazgos: Tráquea y bronquios principales permeables. En el parénquima pulmonar se observan signos de una enfermedad intersticial caracterizada por la presencia de opacidades lineales de predominio subpleural asociado a aumento de densidad en vidrio esmerilado en las mismas zonas de reticulado descrito y bronquiectasias por tracción. No se observan zonas de panalización. Las alteraciones descritas presentan distribución parcheada, pero son relativamente homogéneas en el grado de compromiso. Las alteraciones descritas presentan predominio basal que compromete los senos costofrénicos. No se observan evidencias de atrapamiento aéreo ni opacidades nodulares. Grandes vasos de configuración y calibre conservado. Ateromatosis aórtica y de arterias coronarias. Corazón de tamaño normal. No se observan linfonodos hiliares o mediastínicos aumentados de tamaño. Pequeño traqueocele derecho.
Impresión: Hallazgos compatibles con enfermedad pulmonar intersticial con signos de fibrosis. Por sus características puede corresponder a una neumonia intersticial usual o a una neumonia intersticial no específica variedad fibrosa.